Informe de TC de tórax
Antecedentes: Neoplasia de ovario etapa IV en tratamiento con quimioterapia.
Descripción de hallazgos: Tráquea y bronquios permeables. Al comparar con estudio anterior han aparecido pequeños focos de relleno alveolar de aspecto nodular rodeados de halo de vidrio esmerilado, más evidentes en el segmento anterior del lóbulo inferior derecho y segmento anterior del lóbulo superior de este mismo lado. No se identifican nódulos sospechosos. Leve reticulado subpleural bilateral que estaba presente previamente. Superficies pleurales normales. Aorta torácica y arteria pulmonar de calibre conservado. Corazón de tamaño normal. Linfonodos hiliares y mediastínicos sin alteraciones. No se observan adenopatías cervicales inferiores axilares. Estructura ósea sin lesiones destructivas o infiltrativas.
Impresión diagnóstica: Pequeños focos de relleno alveolar de aspecto nodular bilaterales, posiblemente un compromiso inflamatorio. Leve reticulado subpleural bilateral que estaba presente previamente.